Tomografía computada de tórax

Descripción de hallazgos:
Tráquea y bronquios principales permeables. Estructuras vasculares mediastínicas de trayecto y calibre normales. Escasas placas calcificadas en las paredes aórticas. No se observa linfonodos mediastínicos aumentados de tamaño. Corazón de tamaño normal. Pericardio fino. Gran hernia hiatal con ascenso del fondo gástrico. No se observan signos de enfermedad pulmonar intersticial ni de la vía aérea Pequeño nódulo sólido de 3 mm de diámetro en el segmento apicoposterior de lóbulo superior izquierdo.

Impresión diagnóstica:
Sin evidencia de enfermedad pulmonar difusa. Ateromatosis aórtica. Hernia hiatal. Pequeño nódulo de naturaleza determinada en el lóbulo superior izquierdo